Tomografía computada de tórax

Hallazgos:
Árbol tráqueo-bronquial principal permeable. Pulmones bien insuflados, sin focos de condensación ni nódulos. Gran imagen quística aérea que ocupa la mitad exterior del hemitórax derecho, con pared que contacta al parénquima pulmonar de mayor grosor, formando un ángulo obtuso con este. Engrosamiento septal parcheado, de predominio periférico, más notorio a izquierda, con panalización bilateral y algunas zonas de aumento de la atenuación en vidrio esmerilado. Además se observa bronquiectasias y bronquiolectasias por tracción. En el segmento basal anterior del lóbulo inferior derecho se observa una opacidad focal periférica de 2,5 cm de diámetro, con imagen aerea central. Leve derrame pleural basal derecho. Múltiples adenopatías mediastínicas hipodensas, algunas de ellas confluentes. Las de mayor tamaño en localización subcarinal y paraesofágica, de hasta 4,8 cm. Nodulos en la superficie pleural parietal derecha, de hasta 11 mm. Grandes vasos mediastínicos de calibre normal, con aorta torácica elongada. Corazón de tamaño normal. Incidentalmente se observa parte de cálculo de 11 mm (1410 UH) en la pelvis renal izquierda, que determina moderada hidronefrosis. Discopatías degenerativas multisegmentarias, con acuñamiento anterior del cuerpo vertebral D10.

Impresión:
Imagen compatible con gran bula en pulmon derecho. Enfermedad pulmonar difusa con elementos de fibrosis, sin patrón típico de UIP Opacidad focal periférica en lóbulo inferior derecho. En el diagnostico diferencial considerar lesión neoplásica. Adenopatías mediastínicas y nódulos pleurales. Urolitiasis izquierda con hidronefrosis moderada